INFORME DE TC DE TÓRAX
HALLAZGOS: Árbol traqueobronquial principal permeable. No se observan focos de condensación ni aparición de nódulos pulmonares. Bandas atelectásicas subsegmentarias bibasales. Tenues opacidades en vidrio esmerilado de ambos lóbulos inferiores, mayor a derecha, sin cambios. Superficies pleurales y pericardio sin alteraciones. Corazón de tamaño normal. Hipodensidad apical VI, sin variación. Grandes vasos mediastínicos de trayecto y calibre conservado. Placas de ateroma parcialmente calcificadas aórticas y en arteria subclavia izquierda, Destaca pequeña placa ulcerada en aorta descendente a nivel de T10. Linfonodos mediastínicos de tamaño normal. Esqueleto torácico sin lesiones de aspecto destructivo. Foco de enostosis en cuerpo vertebral dorsal medio.
IMPRESIÓN: Examen sin evidencias de diseminación al tórax Leve ateromatosis aórtica y de tronco vasculares supraórticos, con pequeña placa de alto riesgo en aorta descendente. Resto sin cambios.